INFORME DE TC DE TÓRAX
HALLAZGOS: Se identifican zonas de defectos de llene de ramas de la arteria pulmonar para segmento superior del LID, la que se encuentra de calibre levemente aumentado, con aspecto de trombos. Existen otras zonas de posible tromboembolismo en ramas segmentarias del LII. Tronco de la arteria pulmonar de 26 mm de diámetro. Cámaras cardiacas de tamaño conservado, con relación VD/VI < 1. Árbol traqueo-bronquial principal permeable. Campos pulmonares sin imágenes de condensación ni nódulos. Banda atelectásica basal derecha. Superficies pleurales y pericardio sin alteraciones. Corazón de tamaño normal. Grandes vasos mediastínicos de trayecto y calibre normales. Placas de atereroma calcificadas en arco aórtico y aorta descendente. No se observan linfonodos mediastínicos aumentados de tamaño. Esqueleto torácico sin lesiones traumáticas ni infiltrativas evidentes. Aumento de volumen del plano epidérmico dorsal derecho.
IMPRESIÓN DIAGNÓSTICA: Signos sospechosos de tromboembolismo pulmonar de rama para el segmento superior del LID y ramas para el LII, sin signos de sobrecarga derecha. Se sugiere mejor caracterización con angio TC de tórax. Se deriva paciente a urgencias. Ateromatosis cálcica de arco aórtico y aorta descendente.